TC de tórax
Hallazgos: Adecuada opacificación de la arteria pulmonar y sus ramas centrales y límite en ramas periféricas, no identificando trombos en estas condiciones. Tronco arterial pulmonar de calibre conservado, mide 27 mm. Restantes grandes vasos mediastínicos de calibre y trayecto conservados. Corazón de tamaño conservado. No se identifica derrame pericárdico. No se observan adenopatías mediastínicas. Vía aérea principal permeable. No se identifica focos de condensación ni nódulos sospechosos. Esqueleto sin lesiones traumáticas ni infiltrativas.
Impresión diagnóstica: Examen sin evidencia de tromboembolismo pulmonar.